Hallazgos: Árbol traqueo-bronquial principal permeable. No se observan focos de condensación. Persisten nódulos descritos en examen previo, todos de forma y tamaño similar, sin cambios (imágenes 208, 214, 238). Superficies pleurales y pericardio sin alteraciones. Corazón de tamaño normal. Ateromatosis aortocoronaria. Grandes vasos mediastínicos de calibre y trayecto normales. No se observa linfonodos de tamaño mayor a 10 mm. Esqueleto torácico sin lesiones líticas ni infiltrativas evidentes.
Impresión diagnóstica: Nódulos pulmonares bilaterales indeterminados, similares a estudio previo. Resto sin cambios.